Descripción de hallazgos:
Árbol traqueo-bronquial principal permeable. No se observa focos de condensación ni nódulos sospechosos. Atelectasias subsegmentarias basales izquierdas. Algunos signos de edema intersticial. Actualmente no se observa derrame pleural. Corazón de tamaño normal. Prótesis valvular aórtica. Persiste leve derrame pericárdico con pequeña burbuja de gas en el receso lateral de menor tamaño. Grandes vasos mediastínicos permeables. El tronco arterial pulmonar mide 40 mm. Leve cantidad de líquido a nivel del mediastino anterior retroesternal, sin cambios significativos respecto estudio previo. No se observa colecciones mediastínicas. Linfonodos mediastínicos menores de 10 mm. No se observa adenopatías hiliares. Persiste aumento de volumen y densidad de partes blandas de la pared torácica izquierda en el sexto espacio intercostal anterior, similar a estudio previo. Alambres de esternotomía continuos. No se observa lesiones óseas destructivas.

Impresión:
Examen sin cambios significativos.